Tomografía computada de tórax

Hallazgos:
Vía aérea central permeable, leve engrosamiento difuso de las paredes bronquiales. No se observan imágenes de condensación. Persisten tenues densidades nodulares pequeñas centrolobulillares en lóbulos superiores. Atelectasia subsegmentarias en segmento medial del lóbulo medio y língula. Superficies pleurales sin alteraciones. Mínimo derrame pericárdico. Leve engrosamiento difuso del pericardio sin calcificación. Corazón de tamaño aumentado. Grandes vasos mediastínicos de trayecto conservado. El tronco de la arteria pulmonar mide 31 mm. Placas de ateroma calcificadas en aorta torácica y arterias coronarias. No se aprecia linfonodos mediastínicos aumentados de tamaño. Linfonodo hiliar izquierdo calcificado. No se identifica lesiones óseas destructivas. Caja de desfibrilador en cuadrante superior derecho de pared torácica con extremo distal de electrodos en aurícula derecha, ventrículo derecho y vena lateral para ventrículo izquierdo. HALLAZGOS: Atelectasias subsegmentarias en lóbulo medio y língula. Alteración de la vía aérea caracterizada por engrosamiento parietal bronquial difuso. Ateroesclerosis aortocoronaria. Leve engrosamiento y mínimo derrame pericárdico.